TOMOGRAFÍA COMPUTADA DE TÓRAX

HALLAZGOS:
Árbol traqueo-bronquial principal permeable. Pulmones adecuadamente insuflados, sin imágenes de condensación. Nódulo calcificado de 3 mm en LSD (imagen 30), benigno. No se observa nódulos pulmonares sospechosos. Superficies pleurales y pericardio sin alteraciones. Corazón de tamaño normal. Grandes vasos mediastínicos de trayecto y calibre normales. Ateromatosis aórtica y coronaria. No se observa linfonodos mediastínicos aumentados de tamaño. Esqueleto torácico sin lesiones traumáticas ni infiltrativas evidentes. Reservorio de quimioterapia subcutáneo pectoral derecho con catéter con extremo distal insinuado en aurícula derecha.

IMPRESIÓN:
Examen sin evidencias de diseminación intratorácica. Leve ateromatosis aorto-coronaria.